Informe de TC de tórax
Hallazgos: Se compara con TAC previo del 25 de enero del 2010. Persiste un nódulo en el segmento anterior del lóbulo inferior izquierdo adyacente a los clips metálicos. Actualmente mide 6,5 mm. El árbol tráqueo-bronquial principal se observa permeable. Las estructuras vasculares mediastínicas no presentan alteraciones. No observo linfonodos mediastínicos aumentados de tamaño. Corazón de tamaño normal. No observo derrame pericárdico. No observo derrame pleural. Asas de alambre en relación a esternotomía media. Lobectomía tiroidea izquierda.
Impresión diagnóstica: Nódulo del segmento anterior del lóbulo superior izquierdo. Ha experimentado discreto crecimiento en relación a tomografía previa.